Informe de TC de tórax

Hallazgos:
Vía aérea principal permeable. Traqueocele pequeño. No se observa imágenes de condensación. No se observa derrame pleural ni neumotórax. Grandes vasos mediastínicos de trayecto y calibre conservados. Corazón de tamaño normal. Linfonodos mediastínicos de tamaño normal.

Impresión:
Examen sin hallazgos significativos.